Tomografía computada de tórax
Hallazgos: Árbol traqueo-bronquial principal permeable. Opacidades reticulares intralobulillares de distribución periférica forma bilateral con gradiente ápico-basal y escasas bronquiolectasias por tracción. No se observan fenómenos de panalización. No se observan imágenes de condensación ni nódulos mayores a 3 mm. Corazón de tamaño normal. No se observa derrame pericárdico. Derrame pleural derecho laminar. Grandes vasos mediastínicos de trayecto y calibre normales. Calcificaciones parietales aórticas. Múltiples estructuras tubulares periesofágicas distales, posiblemente várices. Linfonodos mediastínicos de tamaño normal, algunos calcificados paratraqueales inferiores bilaterales. Esqueleto torácico sin evidencias de lesiones destructivas. Signos de daño hepático crónico asociado esplenomegalia y leve ascitis.
Impresión: Enfermedad pulmonar difusa intersticial fibrosa con patrón de posible UIP. Derrame pleural derecho laminar. Daño hepático crónico con signos de hipertensión portal.